Tomografía computada de tórax

Hallazgos:
Arbol traqueo bronquial principal permeable. Pequeños focos de condensación y densidades en vidrio esmerilado intralobulillares multifocales en ambos lóbulos superiores e inferiores, en mayor número y tamaño a derecha. No se observa enfisema. Linfonodo paratraqueal derecho de 1,7 cm de diámetro. Linfonodo paratraqueal izquierdo de 1.4 cm de diámetro. Linfonodo subcarinal de 2.2 cm de diámetro. Cámaras cardíacas de tamaño normal. No se observa derrame pleural. No se observa derame pericárdico.

Impresión:
Las opacidades pulmonares lobulillares son sugerentes de un cuadro infeccioso multifocal. Linfonodos mediastínicos aumentados de tamaño, posiblemente reactivos. Sin evidencias sugerentes de enfisema.